TC DE TÓRAX
HALLAZGOS: Artefacto de movimiento. Adecuado contraste de arteria pulmonar y ramas principales. En rama subsegmentaria basal posterior del lóbulo inferior derecho y rama segmentaria lingular inferior se observa pequeño defecto de llene sugerente de trombo. Corazón de tamaño normal, con una relación ventrículo derecho-ventrículo izquierdo menor a uno. Aorta torácica de calibre normal. No se observa linfonodos mediastínicos aumentados de tamaño. Vía aérea principal permeable. No se observa imágenes de condensación. No se observa derrame pleural ni neumotórax.
IMPRESIÓN DIAGNÓSTICA: Imagen sugerente de tromboembolia pulmonar segmentaria y subsegmentaria, sin signos de sobrecarga del VD.